Tomografía computada de tórax

Descripción de hallazgos:
Examen técnicamente adecuado, con buena opacificación de la arteria pulmonar y sus ramas. No se identifica defectos de llene compatibles con trombo. Tronco de la arteria pulmonar de 28 mm de diámetro. Resto de los grandes vasos mediastínicos de calibre normal. Ateromatosis parcialmente calcificada de la aorta y vasos supraaórticos. Cámaras cardiacas aumentadas de tamaño, especialmente de aurícula derecha. Relación VD/VI < 1. No se observan linfonodos mediastínicos aumentados de tamaño. Leve derrame pleural izquierdo, sin signos de loculación. Vía aérea central permeable. Pulmones adecuadamente insuflados, sin imágenes de condensación ni nódulos sospechoso. Engrosamiento septal liso difuso predominante en lóbulos inferiores asociado a engrosamiento del intersticio axial. Nódulo tiroideo calcificado de 5 mm a izquierda. Esqueleto torácico sin lesiones óseas de aspecto agresivo. Cambios degenerativos dorsales multisegmentarios.

Impresión:
Estudio sin signos categoricos de tromboembolismo pulmonar. Cardiomegalia, especialmente de aurícula derecha. Signos de congestión pulmonar.